TC de tórax

Hallazgos:
Árbol tráqueo-bronquial principal permeable. No se identifica focos de condensación. Pequeño nódulo sólido en el segmento basal-lateral del lóbulo inferior derecho, de 3 mm (imagen N°100). Grandes vasos mediastínicos de calibre y trayecto conservado. Corazón de tamaño normal. Pericardio sin alteraciones. No se observa derrame pleural. No se observa linfonodos mediastínicos aumentados de tamaño. Esqueleto torácico sin lesiones óseas traumáticas ni infiltrativas evidentes.

Impresión:
Nódulo pulmonar derecho de naturaleza indeterminada.